Hallazgos:
Vía aérea principal permeable. Condensación en los segmentos basales del lóbulo inferior izquierdo asociado a moderado derrame pleural ipsilateral, con densidad de agua y un espesor de hasta 3,5 cm. Atelectasias lineales basales derechas y leve derrame pleural ipsilateral. Nódulo de 7 mm en la periferia del segmento lateral del lóbulo medio. Cardiomegalia. Leve derrame pericárdico y mínimo derrame pleural derecho. Aorta ascendente y descendente de trayecto y calibre normales. Tronco de la arteria pulmonar en rango límite alto, mide 32 mm. Adenopatías paratraqueales derechas de hasta 10 mm. Incidentalmente, se observan múltiples cálculos en la vesícula biliar. Esqueleto torácico sin alteraciones.

Impresión diagnóstica:
Derrame pleural bilateral de mayor cuantía a izquierda, asociado a atelectasias a derecha y condensación atelectásica a izquierda. Nódulo pulmonar de naturaleza indeterminada. Adenopatías mediastínicas Colelitiasis.